INFORME DE TC DE TÓRAX

HALLAZGOS:
Se obtiene contraste adecuado de la arteria pulmonar y sus ramas. No se observa defecto de llene sugerente de trombos. El tronco de la arteria pulmonar se observa calibre normal (mide 2,6 cm). Cámaras cardiacas de tamaño normal. Relación VD - VI menor a 1. No se observa foco de condensación. El árbol traqueo bronquial principal se observa permeable. Finas bandas atelectásicas en el segmento basal lateral del lóbulo inferior derecho. Pequeño foco de condensación periférico de base pleural en el segmento posterior del lóbulo superior derecho. No se observa derrame pleural. No se observan linfonodos mediastínicos aumentados de tamaño.

IMPRESIÓN:
Examen negativo para tromboembolismo pulmonar.